TC de tórax

Hallazgos:
Examen técnicamente adecuado, con buena opacificación de la arteria pulmonar y sus ramas. No se observa defectos de llene en el árbol arterial pulmonar compatibles con trombos. El tronco de la arteria pulmonar mide 28 mm de diámetro. Cámaras cardiacas de tamaño conservado, con relación VD/VI < 1. Linfonodos mediastínicos de hasta 10 mm. Superficies pleurales y pericardio sin alteraciones. Árbol traqueo-bronquial principal permeable. Opacidades en vidrio esmerilado de distribución periférica y peribroncovascular, con compromiso de todos los lóbulos pulmonares, asociadas a pequeños focos de condensación en los segmentos ápico posterior y lingular del lóbulo superior izquierdo. Condensación - atelectasia de los segmentos basales de los lóbulos inferiores. Esqueleto torácico sin lesiones de aspecto agresivo.

Impresión diagnóstica:
Examen sin evidencia de tromboembolismo pulmonar. Hallazgos altamente sugerentes de neumonía por covid 19.